TC de tórax
Descripción de hallazgos: Examen técnicamente adecuado, con buena opacificación de la arteria pulmonar y sus ramas. No se observan defectos de llene en el árbol arterial pulmonar compatibles con trombos. Tronco de la arteria pulmonar de 21 mm de diámetro. Cámaras cardiacas de tamaño conservado, con relación VD/VI < 1. Grandes vasos mediastínicos sin alteraciones. Aorta de calibre conservado, permeable, con múltiples placas ateromatosas calcificadas. No se observan linfonodos mediastínicos aumentados de tamaño. Superficies pleurales y pericardio sin alteraciones. Árbol traqueo-bronquial principal permeable. Enfisema centro lobulillar de predominio en ambos lóbulos inferiores. No se observan nódulos mayores de 3 mm. Pequeñas atelectasias subsegmentarias en ambas bases. Esqueleto torácico sin lesiones.
Impresión: Examen sin evidencias de tromboembolismo pulmonar. Enfisema pulmonar centrilobulillar difuso. Pequeñas atelectasias bibasales. Ateromatosis cálcica aórtica.